TOMOGRAFÍA COMPUTADA DE TÓRAX

HALLAZGOS:
Tráquea y bronquios principales permeables y de calibre conservado. Engrosamiento de paredes bronquiales en las regiones centrales de ambos pulmones, lo que puede estar dado por edema intersticial. Derrame pleural bilateral, mayor a derecha. En la región superior, este derrame no sigue la situación declive, lo que sugiere que este derrame está loculado. Luego del uso de contraste endovenoso, no se observa evidente engrosamiento de las hojas pleurales, por lo que esta morfología también podría estar dado por fenómenos adherenciales. Condensación en la región posterior del lóbulo inferior derecho, asociado al derrame. Foco de condensación periférico en el lóbulo medio. Corazón difusamente aumentado de tamaño. Ateromatosis aórtica y de arterias coronarias. En el mediastino, se observan linfonodos levemente aumentados de tamaño, posiblemente reactivo.

IMPRESIÓN:
Derrame pleural bilateral, mayor a derecha, con signos de loculación en este lado. Pequeño foco de condensación periférico en lóbulo medio. Condensación asociada al derrame en lóbulos inferiores. Cardiomegalia. Ateromatosis aortica y de arterias coronarias